Informe de TC de tórax
Antecedentes: Obs enfermedad pulmonar difusa.
Hallazgos: Vía aérea permeable y de calibre normal. No se observan focos de condensación o nódulos mayores de 5 mm. Enfisema pulmonar centrolobulillar y paraseptal moderado mayor en las regiones superiores. Pleura normal. Aorta de trayecto y calibre conservado. Aterosclerosis aórtica. Arteria pulmonar de calibre normal. Las cavidades cardíacas derechas son prominentes. Linfonodos hiliares y mediastínicos de tamaño normal. Esófago de grosor conservado. Espondilosis y acentuación de la cifosis dorsal.
Impresión diagnóstica: Examen sin evidencias de enfermedad intersticial. Enfisema pulmonar moderado.